TOMOGRAFÍA COMPUTADA DE TÓRAX

DESCRIPCIÓN DE HALLAZGOS:
Árbol tráqueo-bronquial principal permeable. Pulmones bien insuflados, sin imágenes de condensación. Nódulo calcificado de 3 mm en el segmento basal lateral del LID. Atelectasia subsegmentaria lingular. No se observa derrame pleural. Grandes vasos mediastínicos de trayecto y calibre normal. Placas de ateroma de la pared aórtica, algunas calcificadas. Corazón de tamaño normal, sin derrame pericárdico. No se observa linfonodos mediastínicos aumentados de tamaño.

IMPRESIÓN:
Examen sin hallazgos sugerentes de enfermedad linfoproliferativa en el tórax. Ateromatosis aórtica.